Informe de TC de tórax

Descripción de hallazgos:
Examen técnicamente adecuado, con buena opacificación de la arteria pulmonar y sus ramas. No se observan defectos de llene en el árbol arterial pulmonar compatibles con trombos. Cámaras cardiacas de tamaño conservado, con relación VD/VI < 1. Tronco de la arteria pulmonar de 26 mm de diámetro. Ateromatosis calcificada aórtica, troncos supraaórticos y arterias coronarias. Resto de los grandes vasos mediastínicos sin alteraciones. No se identifican adenopatías mediastínicas No se observa derrame pleural ni pericardico. Tráquea de trayecto tortuoso. Árbol traqueo-bronquial principal permeable. Importante ascenso del hemidiafragma derecho, con disminución de volumen del campo pulmonar ipsilateral. No se identifican focos de condensación ni nódulos pulmonares de aspecto sospechoso. Bandas atelectásicas en el lóbulo medio, língula y en ambos lóbulos inferiores No se identifican lesiones óseas torácicas destructivas.-

Impresión diagnóstica:
Examen sin evidencias de tromboembolismo pulmonar. Importante ascenso del hemidiafragma derecho, con disminución de volumen del campo pulmonar ipsilateral. Ateromatosis calcificada aórtica, troncos supraaórticos y arterias coronarias.